Tomografía computada de tórax

Hallazgos:
Árbol traqueo-bronquial principal permeable. Pulmones sin imágenes de condensación. Nódulo pulmonar sólido de 4 mm en el lóbulo inferior derecho (imagen 164). Superficies pleurales y pericardio sin alteraciones. Corazón de tamaño normal. Grandes vasos mediastínicos de trayecto y calibre normales. No se observan linfonodos mediastínicos aumentados de tamaño. Esqueleto torácico sin lesiones traumáticas ni infiltrativas evidentes. Imagen cistoídea de aspecto no agresivo de 8 mm, en la cabeza humeral derecha. Nódulo tiroideo calcificado en el lóbulo izquierdo de 10 mm y otro pequeño en el en el derecho de 3 mm. Con reservorio en región pectoral derecha con extremo distal en aurícula ipsilateral.

Impresión:
Nódulo pulmonar derecho de naturaleza indeterminada. Nódulos tiroideos.